Informe de TC de tórax

Antecedentes:
Neoplasia de colon en quimioterapia. Comparación: PET/CT del 9 de julio de 2019.

Hallazgos:
Los nódulos pulmonares han disminuido de tamaño p.ej. El nódulo del segmento superior izquierdo medía 15 mm y mide 11 mm en este estudio y un nódulo del lóbulo inferior derecho que medía 18 mm mide 15 mm en este control. No han aparecido otros nódulos ni focos de condensación. Pleura normal. Aorta de trayecto y calibre conservado con placas de ateroma parietales. Arteria pulmonar de calibre normal. Corazón con prominencia de las cavidades derechas. Ganglios mediastínicos de tamaño normal. Adenopatía hiliar derecha que medía 12 mm de eje menor, mide 8 mm. Estructura ósea sin lesiones. Pared torácica normal.

Impresión diagnóstica:
Disminución de tamaño de nódulos pulmonares. Disminución de tamaño de la adenopatía hiliar derecha.